Informe de TC de tórax
Hallazgos: Vía aérea principal permeable, con secreciones en el lumen de la tráquea. Nódulos pulmonares bilaterales, la mayoría calcificados. Enfisema centro lobulillar y paraseptal bilateral mayor en los lóbulos superiores. No se observa derrame pleural. Engrosamiento pleural focal en segmento basal posterior del lóbulo inferior derecho. Aorta ascendente en tamaño en límites normal superior, mide 39 mm. Corazón aumentado de tamaño. Extensas calcificaciones en planos valvulares aórticos y mitral. Calcificaciones parietales aórticas, con compromiso de la aorta ascendente, arco y aorta descendente. Calcificaciones en arterias coronarias. Linfonodos mediastínicos paratraqueales superiores derecho, prevasculares, supraclaviculares, subaórticos, subcarinales, paratraqueales inferiores bilaterales, para aórticos izquierdos de hasta 16 mm en la región subcarinal. Hipoplasia del cuarto arco costal derecho.
Impresión: Enfisema pulmonar. Engrosamiento pleural focal derecho. Ateromatosis cálcica aórtica, y de arterias coronarias. Cardiomegalia. Signos de valvulopatía aórtica y mitral.